TC DE TÓRAX

HALLAZGOS:
Árbol traqueo-bronquial principal permeable. Pulmones adecuadamente insuflados sin imágenes de condensación. Nódulo pulmonar de 4 mm en el segmento apical del LSD (imagen 42), sin cambios. Nódulo de 6.1 mm en segmento basal anterior de LID (imagen 171), previamente media 6.5 mm. Opacidad nodular de 13 mm en segmento basal posterior del LII (imagen 224) de LII, sin cambios. No han aparecido nuevos nódulos en relación a estudio previo. Superficies pleurales y pericardio sin alteraciones. Corazón de tamaño normal. Grandes vasos mediastínicos de trayecto normal. Tronco de la arteria pulmonar levemente aumentado de calibre, mide 31mm de diámetro. Ateromatosis aortica leve. No se observan linfonodos mediastínicos aumentados de tamaño. Esqueleto torácico sin lesiones traumáticas ni infiltrativas evidentes. Lesión hepática hipodensa de 20 mm descrita previamente, sin cambios significativos.

IMPRESIÓN:
Nódulos pulmonares sin cambios respecto a estudio previo. Leve aumento de calibre de la arteria pulmonar. Ateromatosis aortica.